Hallazgos: Vía aérea principal permeable. Grandes vasos mediastínicos de trayecto y calibre normal. Pulmones bien insuflados, sin imágenes de condensación. Nódulo sólido de 6 mm en el segmento basal posterior del LII, de contorno bien delimitado, de mayor densidad en la región central. No se observa derrame pleural. No se observa linfonodos mediastínicos aumentados de tamaño. Linfonodo pre aórtico de tamaño normal. Corazón de tamaño normal. Cambios degenerativos de columna dorsal. No se observan lesiones óseas de aspecto agresivo.
Impresión diagnóstica: Nódulo sólido en LII de naturaleza indeterminada.